Tomografía computada de tórax
Descripción de hallazgos: Árbol tráqueo-bronquial principal permeable. Grandes vasos mediastínicos de trayecto y calibre normal. Calcificaciones parietales aorticas. Escaso enfisema centrolobulillar. Nódulo de 3 mm en el segmento anterior del LSD. No se observa derrame pleural. No se observa linfonodos mediastínicos aumentados de tamaño. Corazón de tamaño normal. Calcificación de arterias coronarias.
Impresión: Pequeño nódulo pulmonar de aspecto inespecifico. Ateromatosis calcica aortica y coronaria.